INFORME DE TC DE TÓRAX

HALLAZGOS:
Tráquea y bronquios permeables y de calibre normal. Opacidades hipoventilatorias posteriores bilaterales. No se observan nódulos pulmonares ni focos de consolidación. Grandes vasos de configuración normal. La aorta ascendente mide 26 mm., la descendente 24 mm. El tronco de la arteria pulmonar mide 24 mm. Corazón de tamaño normal. Linfonodos hiliares y mediastínicos sin alteración. Enfermedad degenerativa de columna dorsal.

IMPRESIÓN:
Examen sin hallazgos significativos.